TC de tórax

Descripción de hallazgos:
Bandas atelectásicas bibasales. Tenue opacidad en vidrio esmerilado en el segmento basal posterior del lóbulo inferior izquierdo, probablemente de naturaleza inflamatoria o infecciosa. Los dos nódulos pulmonares del lóbulo inferior izquierdo no presentan cambios. Bronquiectasias cilíndricas en segmento medial y superior del LID y medial del LM, mayores a derecha, sin cambios. Superficies pleurales sin alteraciones. Corazón de tamaño normal. Pericardio sin alteraciones. Grandes vasos mediastínicos de trayecto y calibre conservado. Calcificaciones parietales en el arco aórtico, origen de los troncos supraaórticos y anillo valvular aórtico. No se identifican linfonodos mediastínicos aumentados de tamaño. Nódulo hipodenso en el lóbulo tiroideo derecho sin cambios. Dos pequeñas imágenes redondeadas de densidad metálica de la pared torácica anterior, sin cambios. Lesión hipodensa de márgenes escleróticos, de aspecto no agresivo, en la 6° costilla derecha, sin cambios.

Impresión diagnóstica:
Bronquiectasias bibasales, mayores a derecha, sin cambios. Pequeños nódulos pulmonares en lóbulo inferior izquierdo de aspecto inespecífico, sin cambios respecto a examen previo. Nódulo tiroideo derecho. Foco en vidrio esmerilado del LII, posiblemente inflamatorio.